TC de tórax

Descripción de hallazgos:
Vía aérea central principal permeable. Finas bandas parenquimatosas y escasas bronquiolectasias apicales derechas, de aspecto cicatricial. No se identifican imágenes de condensación. Pequeño nódulo pulmonar en lóbulo superior derecho de 4 mm, inespecífico (imagen 130). Corazón de tamaño normal. Pericardio fino, sin derrame. Superficies pleurales sin alteraciones. Grandes vasos mediastínicos de calibre y trayecto conservado. Finas placas calcificadas parietales en el arco aórtico y aorta descendente. Linfonodos mediastínicos de tamaño normal. Pequeños linfonodos epipericárdicos derechos y adyacentes a la vena cava inferior de 6 mm. Esqueleto torácico sin lesiones agresivas evidentes.

Impresión diagnóstica:
Mínima ateromatosis aórtica.